Hallazgos:
Árbol traqueo-bronquial principal permeable. No se observa imágenes de condensación. En el pulmón derecho se observan nódulos vidrio en esmerilado de 6 mm en los segmentos apical y posterior del lóbulo superior derecho (imágenes 57 y 104) y de 7 mm en el segmento anterior del lóbulo superior derecho (imagen 93); nódulos sólidos de 3 mm en el segmento lateral del lóbulo medio (imagen 150), de 4 mm en el segmento basal lateral del lóbulo inferior derecho (imagen 172) y en el segmento basal lateral del lóbulo inferior izquierdo de 4 mm (imagen 192). Superficies pleurales y pericardio sin alteraciones. Corazón de tamaño normal. Grandes vasos mediastínicos de trayecto y calibre normales. Placas de ateroma de predominio hipodenso en la aorta descendente. No se observa linfonodos mediastínicos aumentados de tamaño. Esqueleto torácico sin lesiones destructivas. Pequeña hernia hiatal por deslizamiento. Cicatriz cortical renal izquierda.

Impresión:
Nódulos pulmonares bilaterales, algunos de ellos en vidrio esmerilado, de naturaleza indeterminada. Se sugiere controlar en 3 - 6 meses. Pequeña hernia hiatal. Ateromatosis aórtica.